Informe de TC de tórax

Hallazgos:
Árbol traqueo-bronquial principal permeable. Atelectasias bibasales subsegmentarias. No se identifican imágenes de condensación ni nódulos mayores de 6 mm. Superficies pleurales y pericardio sin alteraciones. Corazón de tamaño normal. Grandes vasos mediastínicos de trayecto y calibre normales. No se observan linfonodos mediastínicos aumentados de tamaño. Fracturas no desplazadas de los arcos costales anteriores izquierdos sexto y principalmente del séptimo

Impresión:
Fracturas costales izquierdas no desplazadas.